Descripción de hallazgos: Se compara los nódulos visualizados en los siguientes segmentos (medida anterior en paréntesis) Lateral del lóbulo medio: 3 mm. (3 mm.). Apical del lóbulo superior derecho: 2 mm. (2 mm.). Opacidades nodulares en el pulmón derecho en relación a la cisura menor, sin cambios al comparar con estudios previos. Los nódulos que eran visibles en examen anterior sugerentes de compromiso inflamatorio de la vía aérea ya no se observan. Enfisema pulmonar centrolobulillar. La aorta ascendente mide 34 mm. y la descendente 23 mm. El tronco de la arteria pulmonar principal mide 28 mm. Corazón de tamaño normal. Pericardio normal. Calcificaciones en la pared aórtica. Oclusión de la arteria subclavia izquierda en su origen. Vía venosa con extremo en vena cava superior.
Impresión: Nódulos pulmonares sin cambios al comparar con estudios previos. Regresión de los nódulos sugerentes de compromiso inflamatorio visibles en estudio anterior. Oclusión de la arteria subclavia izquierda en su origen. Arterioesclerosis aórtica.